TC de tórax

Hallazgos:
Examen técnicamente adecuado, con buena opacificación de la arteria pulmonar y sus ramas. No se observan defectos de llene en el árbol arterial pulmonar compatibles con trombos. Tronco de la arteria pulmonar de 28 mm de diámetro. Cardiomegalia a expensas de cámaras izquierdas, con relación VD/VI < 1. Grandes vasos mediastínicos sin alteraciones. Calcificaciones parietales marginales en el arco aórtico. No se observan linfonodos mediastínicos aumentados de tamaño. Superficies pleurales y pericardio sin alteraciones. Árbol traqueo-bronquial principal permeable, con pulmones en espiración, lo que dificulta la interpretación del parénquima pulmonar. En el segmento lateral del lóbulo medio se identifica nódulo con atenuación en vidrio esmerilado de 7mm, y dos sólidos de 8 y 7mm de diámetro. Atelectasias subsegmentarias bibasales. Imagen residual en relación a la cisura izquierda. Esqueleto torácico sin lesiones traumáticas ni infiltrativas evidentes.

Impresión diagnóstica:
Examen sin evidencias de tromboembolismo pulmonar. Nódulos pulmonares derechos de naturaleza indeterminada. Ateromatosis aórtica.